Hallazgos:
Árbol tráqueo-bronquial principal permeable. Pulmones bien insuflados. En ambos campos pulmonares se identifican múltiples opacidades pequeñas nodulares en vidrio esmerilado con bordes mal definidos, las de mayor tamaño se ubican en el segmento lateral del lóbulo medio y basal medial derecho miden 11 y 14 mm. respectivamente. No se observa derrame pleural ni neumotorax,. No se observa linfonodos mediastínicos aumentados de tamaño. Corazón de tamaño normal. Grandes vasos mediastínicos de trayecto y calibre normal. Ateromatosis aortica En los segmentos visibles del hemiabdomen superior se identifica aire retroperitoneal.

Impresión:
Múltiples opacidades nodulares bilaterales, pueden corresponder a localizaciones neoplásicas secundarias, si bien no se puede descartar naturaleza inflamatoria. Ateromatosis Aórtica.